INFORME DE TC DE TÓRAX

DESCRIPCIÓN DE HALLAZGOS:
Examen técnicamente adecuado, con buena opacificación de la arteria pulmonar y sus ramas. Defecto de llene central en la arteria para segmento basal posterior del lóbulo inferior derecho. Tronco de la arteria pulmonar de calibre normal, mide 22 mm a nivel de la bifurcación. Cámaras cardiacas de tamaño conservado, con relación VD/VI < 1. Grandes vasos mediastínicos de calibre trayecto normales. Ateromatosis calcificada del arco aórtico. Superficies pleurales y pericardio sin alteraciones. Leve derrame pleural izquierdo. No se observan linfonodos mediastínicos aumentados de tamaño. Árbol traqueo-bronquial principal permeable, con secreciones en el bronquio izquierdo y un tampón mucoso en bronquio para el lóbulo inferior ipsilateral. No se observan imágenes de condensación ni nódulos sospechosos. nódulo subpleural de 4 mm en el segmento lateral del lóbulo medio (imagen 242). Nódulo de 6 mm en segmentos superior lingular (imagen 229). Granuloma calcificado de 5 mm en segmento apical del lóbulo superior derecho. Atelectasias subsegmentarias bibasales. Tenue retículo posterior y basal, algo mas marcado en LSI, probablemente por hipoventilación. Esqueleto torácico sin lesiones. Espondilosis dorsal.

IMPRESIÓN:
Tromboembolismo pulmonar agudo de la arteria para segmento posterior del lóbulo inferior derecho, sin sobrecarga ventricular derecha. Derrame pleural izquierdo leve. Ateromatosis aórtica. Nódulos pulmonares bilaterales, de naturaleza indeterminada.